Tomografía computada de tórax

Hallazgos:
Tráquea y bronquios principales permeables. Compromiso pulmonar difuso caracterizado por opacidad reticular de distribución preferente basal, cortical, asociado a escasos quistes, y abundantes bronquiolectasias por tracción, sin panalización como hallazgo predominante. En el mediastino se observan numerosos linfonodos, aunque de menos de 10 mm. El corazón y los grandes vasos son de calibre y trayecto normales, hay algunas calcificaciones aórticas y coronarias. No observo derrame pleural ni pericárdico.

Impresión diagnóstica:
Enfermedad pulmonar difusa con elementos de fibrosis, con patrón de posible UIP. Ateromatosis aortocoronaria.